Tomografía computada de tórax
Hallazgos: Insuflación pulmonar adecuada. En el segmento posterior del lóbulo superior derecho se observa un foco de condensación periférico, algo aplanado y de forma triangular, Se compara con tomografía computada previa del 10 de Junio del 2001 apreciándose discreta disminución de tamaño de esta imagen. Escasas imágenes de broncograma en su interior, En el parénquima pulmonar adyacente se observan algunas densidades centrolobulillares aisladas. El árbol traqueobronquial principal se observa permeable. No se observa linfonodos mediastínicos aumentados de tamaño. Las estructuras vasculares mediastínicas no presentan alteraciones. Cámaras cardiacas de tamaño normal. Calcificaciones en arterias coronarias.
Impresión: Foco de condensación periférico del lóbulo superior derecho, los diagnósticos diferenciales inlcuyen neumonía versus infarto pulmonar . La presencia de densidades centrolobulillares satélites apoya más el diagnóstico de una lesión inflamatoria. La discreta disminución del tamaño y su forma aplanada hacen menos planteable una lesión neoplásica. Se sugiere control en un plazo no superior a un mes, para corroborar la resolución de esta imagen.